Hallazgos: Aorta ascendente, arco aórtico y aorta descendente de calibre y trayecto normal. No se observan imágenes de flap, hematomas intramurales ni úlceras penetrantes. Las medidas de la aorta son: Anillo valvular 21 mm. Región sinusal 32 mm. Porción sinotubular 25 mm. Aorta ascendente 24 mm. Arco aórtico 22 mm. Aorta descendente 20 mm. La arteria pulmonar mide 20 mm. No se observan imágenes endoluminales sugerentes de trombos. Corazón de tamaño normal, con válvula protésica mitral. Cambios post quirúrgicos de cirugía de reperfusión miocárdica con arteria mamaria interna izquierda generando un puente a nivel de la descendente anterior. Clips quirúrgicos en el mediastino anterior. No se observan linfonodos mediastínicos mayores de 10 mm. Pericardio engrosado, que puede estar en contexto post quirúrgico. No se observan imágenes de condensación ni nódulos pulmonares de aspecto sospechoso. Atelectasia segmentaria a nivel lingular inferior y del lóbulo inferior izquierdo, de aspecto pasivo, secundario a moderado derrame pleural ipsilateral.
Impresión: Cambios postquirúrgicos de cirugía{ia de revascularización miocárdica. Atelectasia língular y de lóbulo inferior izquierdo secundario a moderado derrame pleural